ANTECEDENTES CLÍNICOS:
Fibrosis pulmonar.

DESCRIPCIÓN DE HALLAZGOS:
Signos enfermedad pulmonar intersticial caracterizado por opacidades lineales irregulares de predominio periférico con extenso vidrio esmerilado y bronquiectasias por tracción. También se observan algunos focos de panalización, subpleural bilateral. El patrón es heterogéneo y predomina en las regiones medias e inferiores. No se observan focos de condensación, micronódulos o signos de atrapamiento aéreo. No se identifican nódulos sospechosos. Superficies pleurales normales, sin derrame. Aorta torácica y arteria pulmonar de calibre conservado. Placas de calcio en la pared aórtica y arteria DA. Corazón de tamaño normal. No se observan adenopatías hiliares o mediastínicas. Ganglio calcificado en la ventana aortopulmonar. Estructura ósea sin lesiones destructivas

IMPRESIÓN DIAGNÓSTICA:
Enfermedad pulmonar intersticial fibrosa que con mayor probabilidad corresponde a una UIP (distribución heterogénea y signos de fibrosis con panalización). La presencia de áreas con vidrio esmerilado y retículo predominante pueden plantear el diagnóstico diferencial con NSIP de predominio fibroso.